TC de tórax
Hallazgos: Examen técnicamente adecuado, con buena opacificación de la arteria pulmonar y sus ramas. Defectos de llene endovasculares compatibles con trombos a nivel de las ramas arteriales del segmento anterior del LSD, segmento medial del lóbulo medio, interlobar y segmentos basal medial, lateral y posterior del LID. Tronco de la arteria pulmonar de 26 mm de diámetro. Relación VD/VI < 1. Ambos valores en rango normal. Grandes vasos mediastínicos de trayecto y calibre normales. Ateromatosis cálcica aórtica y de arterias coronarias. Corazón de tamaño normal. Dispositivo de marcapasos en región pectoral izquierda, con electrodos situados en aurícula derecha y ventrículo derecho. Linfonodos mediastínicos de tamaño conservado. Pequeña hernia hiatal por deslizamiento. Árbol traqueo-bronquial principal permeable. Condensación pulmonar basal posterior derecha de base pleural. Derrame pleural laminar derecho. Nódulo sólido de 22 mm, subpleural basal derecho, homogéneo y de contornos bien delimitados. Bronquiectasias asociadas a retracción del parénquima en ambos ápices pulmonares, de aspecto cicatricial. Esqueleto torácico sin alteraciones significativas.
Impresión diagnóstica: Tromboembolismo pulmonar segmentario derecho, sin signos de sobrecarga ventricular derecha. Condensación pulmonar basal posterior derecha de base pleural, que puede corresponder a foco de hemorragia alveolar o infarto pulmonar. Nódulo sólido basal derecho, de naturaleza indeterminada. Puede corresponder a una lesión fibrosa pleural. Lesiones de aspecto cicatricial en ambos ápices pulmonares.